TC de tórax

Hallazgos:
Árbol traqueo-bronquial principal permeable. No se observan focos de condensación ni nódulos sospechosos. Engrosamientos pleuroapical bilaterales. Tenues opacidades reticulares adyacentes a cambios osteofíticos en columna dorsal. No se observa derrame pleural. Pericardio sin alteraciones. Corazón de tamaño normal. Calcificaciones en vasos coronarios. Grandes vasos mediastínicos de trayecto y calibre conservados. Mínima ateromatosis cálcica aórtica y en tronco arterioso braquiocefálico. El tronco de la arteria pulmonar mide 27 mm. Pequeña adenopatía paratraqueal de 10 mm derecha, inespecífica. Esqueleto torácico sin lesiones de aspecto destructivo ni infiltrativo evidentes. En relación a una articulación esterno-condral izquierda se observa una gruesa calcificación osteofitica de 11 mm. Cambios degenerativos dorsolumbares y en la articulación manubrio esternal. Gran nódulo tiroideo izquierdo de 32 x 43 mm, algo heterogéneo, con algunas calcificaciones.

Impresión:
Cambios degenerativos en articulaciones esterno- condrales. Mínima ateromatosis aortocoronaria. Nódulo tiroideo izquierdo, se sugiere estudiar de forma dirigida con ecografía.